TC de tórax

Hallazgos:
Tubo de traqueostomía bien situado. Resto de árbol bronquial principal permeable. Leve engrosamiento bronquial bilateral. Pulmones adecuadamente insuflados. No se observa foco de condensación. Se observa resolución de atelectasias basales izquierdas y del lóbulo medio descritas en estudio previo. Nódulo de 2 mm en segmento apicoposterior, sin cambios respecto a examen previo. No se observa otros nódulos sospechosos. Superficies pleurales sin alteraciones. Derrame pericárdico leve, similar a estudio previo. Corazón de tamaño normal. Aorta ascendente dilatada, mide 43 mm, similar a estudios anteriores. Presenta placas de ateroma calcificadas. Resto de grandes vasos mediastínicos de calibre y trayecto conservados. No se observa linfonodos aumentados de tamaño. Imagen radiodensa en partes blandas de hemitórax superior izquierdo compatible con marcapasos, con electrodos en orejuela derecha y ventrículo derecho. Esqueleto torácico sin lesiones infiltrativas evidentes.

Impresión diagnóstica:
Nódulo pulmonar izquierdo, sin cambios. Dilatación de la aorta ascendente. Ateromatosis aórtica. Resto sin cambios respecto a estudios previos.